Hallazgos:
Árbol traqueobronquial principal permeable. Dos nódulos sólidos de hasta 6 mm en relación a banda atelectásica subsegmentaria en el LII, sin cambios. Nódulo de 5 mm adosado a vaso en el segmento superior del LII, sin cambios (imagen 108). No ha aparecido nuevos nódulos. Mínimo enfisema centrolobulillar sin cambios. Atelectasias subsegmentarias bibasales. Vasos mediastínicos principales de calibre y trayecto normales, permeables. Ateromatosis cálcica aórtica. Corazón de tamaño normal. Calcificaciones coronarias y de la válvula aórtica. Superficies pleurales y pericardio sin alteraciones. No se observan linfonodos mediastínicos aumentados de tamaño. reservorio de quimioterapia no visualizado. Catéter con extremo distal en vena cava superior. Pequeña hernia hiatal por deslizamiento. No se observan lesiones óseas traumáticas ni destructivas en el esqueleto toráxico.

Impresión:
Nódulos pulmonares izquierdos sin cambios con respecto a examen previo. Mínimo enfisema centrolobulillar. Ateromatosis aorto-coronaria.